TC de tórax
Hallazgos: Examen técnicamente adecuado, con buena opacificación de la arteria pulmonar y sus ramas. No se observan defectos de llene en el árbol arterial pulmonar compatibles con trombos. Tronco de la arteria pulmonar de 33 mm de diámetro. Cámaras cardiacas de tamaño conservado, con relación VD/VI < 1. Grandes vasos mediastínicos sin alteraciones. Ateromatosis aórtica, supraaórtica y de arterias coronarias. No se observan linfonodos mediastínicos aumentados de tamaño. Derrame pleural bilateral mayor a izquierda, sin cambios, con morfología biconvexa hacia el segmento superior izquierdo sugerente de tabicacion. No se observa derrame pericárdico. Árbol traqueo-bronquial principal permeable. Opacidades nodulares en vidrio esmerilado peribroncovasculares, de predominio en LSD y LID, mayores que en estudio previo. Atelectasia cicatricial del lóbulo superior izquierdo y pasiva del lóbulo inferior izquierdo. Atelectasias subsegmentarias en lóbulos medio e inferior derecho. Nódulo de 3 mm en segmento lateral del lóbulo medio, sin cambios. Enfisema de predominio centrolobulillar de predominio en las regiones superiores. Pequeña hernia hiatal. Nódulo tiroideo izquierdo de 8 mm. Lesiones óseas sin variaciones.
Impresión: Examen sin evidencias de tromboembolismo pulmonar. Opacidades en vidrio esmerilado mayores que en estudio previo que sugieren compromiso inflamatorio-infeccioso. Leve derrame pleural bilateral, mayor a izquierda. Resto del estudio sin variaciones.